TC de tórax
Hallazgos: Tráquea y bronquios principales permeables. Leve derrame pleural bilateral. Condensación y disminución de volumen en ambos polos inferiores y regiones posteriores de lóbulos superiores. En el segmento apical del lóbulo superior derecho se visualiza un pequeño nódulo de 4 mm. de diámetro, de aspecto indeterminado. En el mediastino los grandes vasos presentan configuración y calibre normal. Corazón aumentado de tamaño. Cambios post quirúrgicos de re-vascularización miocárdica. No se observan colecciones en el mediastino y lesiones óseas esternales. Tubo traqueal bien situado.
Impresión: Nódulo pulmonar de aspecto indeterminado. Derrame pleural bilateral. Condensación en ambos lóbulos inferiores y segmentos posterior de los superiores que puede ser de origen atelectásico. Corazón aumentado de tamaño. Cambios postquirúrgicos en el mediastino y región anterior de la pared torácica.